TC de tórax
Descripción de hallazgos: Se obtiene contraste adecuado de la arteria pulmonar y sus ramas. Tronco de la arteria pulmonar de calibre normal. No se observa defectos de llene sugerentes de trombo. Relación ventrículo derecho - ventrículo izquierdo menor a uno. Pulmones hipoinsuflados. Arbol traqueobronquial permeable. Foco de condensación en el lóbulo inferior derecho. Bandas atelectásicas en el lóbulo inferior izquierdo y lóbulo medio. Sonda enteral avanzada hasta estómago. Derrame pleural laminar bilateral. Se observa una masa hipodensa en el hígado la que se sugiere estudiar dirigidamente. No se observa signos de edema en el parénquima pulmonar. Adenopatía mediastínica de 13 mm de diámetro adyacente a la arteria carótida primitiva izquierda.
Impresión: Examen negativo para tromboembolismo pulmonar. Masa hepática.